HALLAZGOS:
Se obtuvo buena representación del tronco y las ramas de la arteria pulmonar. Defectos de llenado concordantes con trombos ubicados en arteria interlobar derecha y ramas para los segmentos basales medial, posterior y lateral del lóbulo inferior derecho asociados a condensaciones de base pleural en segmentos basales lateral y posterior compatibles con infartos. A izquierda se observa defectos de llenado compatibles con trombos en ramas para segmentos basales posterior y lateral del lóbulo inferior izquierdo. Calibre del tronco de la arteria pulmonar alcanza 2,3 cm. La relación entre el diámetro del ventrículo derecho y el ventrículo izquierdo es menor a 1. No se observa derrame pericárdico ni derrame pleural. No se identifica linfonodos mediastínicos mayores de 10 mm.

IMPRESIÓN DIAGNÓSTICA:
Trombo embolismo pulmonar en arteria interlobar derecha y ramas segmentarias bilaterales según lo descrito asociado a imágenes de infarto pulmonar en lóbulo inferior derecho.